TC de tórax
Hallazgos: Tráquea y bronquios principales permeables, de calibre normal. Parénquima pulmonar de transparencia conservada, sin focos de condensación, nódulos sospechosos ni otras alteraciones. Aorta y arteria pulmonar de calibre y trayecto normales, no hay adenopatías hiliares, mediastínicas ni supraclaviculares. Remanente tímico de tamaño normal para la edad del paciente, pero que de acuerdo a imágenes disponibles de exploración sistémica parece corresponder a foco de captación ahí descrito. No observo derrame pleural ni pericárdico. No observo lesiones óseas. Cambios post quirúrgicos por encima de la orquilla esternal.
Impresión: Estudio sin hallazgos de significado patológico, el foco de captación descrito parece corresponder a la imagen del timo, que es normal del punto de vista morfológico.